TC de tórax
Descripción de hallazgos: Aorta torácica de calibre conservado, permeable, sin imágenes parietales espontáneamente hiperdensas ni flap de disección. Presenta algunas placas de ateroma mixtas de superficie algo irregular en aorta descendente. Troncos supraaórticos alongados, permeables, con arteria subclavia derecha aberrante, de curso retroesofágico, como variante anatómica. Orígenes de tronco celíaco y arteria mesentérica superior permeables. Tronco de la arteria pulmonar de calibre normal. No se observa defectos de llene sugerentes de trombos en la circulación arterial pulmonar. Corazón de tamaño normal. Calcificaciones en arterias coronarias. Linfonodos mediastínicos menores de 10 mm. Pequeños linfonodos hiliares derechos de hasta 5 mm. No se observa colecciones mediastínicas. Vía aérea principal permeable. No se observa focos de condensación ni nódulos pulmonares sospechosos. Fenómenos atelectásicos bibasales. No se observa derrame pleural. Imagen hiperdensa en el tejido adiposo epipericárdico, inespecífica.
Impresión diagnóstica: Ateromatosis aórtica, con placas de aspecto vulnerable en aorta descendente.